Informe de TC de tórax

Hallazgos:
Árbol traqueo-bronquial principal permeable. Pulmones adecuadamente insuflados, sin imágenes de condensación, con múltiples nódulos pulmonares sólidos bilaterales de distribución al azar, los que han disminuido en numero y tamaño respectoa control previo, a modo de ejemplo un nodulo del LII media 16 mm y ahora no se visualiza (img 98), un nódulo del LID media 14 mm y ahora mide 13mm (img 86), y otro nodulo en este mismo lóbulo media 16 mm y ahora mide 8 mm y se ha cavitado (img 109). Superficies pleurales y pericardio sin alteraciones. Corazón de tamaño normal. Grandes vasos mediastínicos de trayecto y calibre normales. El tronco de la arteria pulmonar mide 29mm de diámetro. Reservorio de quimioterapia en región pectoral izquierda, con extremo de catéter en vena cava superior. Adenopatía paratraqueal inferior derecha de 13mm. y no ha variado, el resto de las adenopatias hiliares derechas y mediastinicas han disminuido de tamaño, por ejemplo un ganglio subcarinal media 14 mm y ahora 7 mm (img 57). Porciones visibles de esqueleto torácico sin lesiones de aspecto agresivo.

Impresión diagnóstica:
Nódulos pulmonares bilaterales compatibles con implantes secundarios que han disminuido en tamaño y numero, algunos se han cavitado. Adenopatías hiliares y mediastinicas que han disminuido de tamaño.